Informe de TC de tórax
Hallazgos: Árbol traqueo-bronquial principal permeable. No se observan focos de condensación ni nódulos sospechosos. Imagen quística aérea de 9 mm en el lóbulo inferior derecho, inespecífica y sin cambios. Superficies pleurales y pericardio sin alteraciones. Corazón de tamaño normal. Grandes vasos mediastínicos de trayecto y calibre conservado. El tronco de arteria pulmonar mide 27 mm. No se observan linfonodos mediastínicos mayores de 10 mm. Esqueleto torácico sin lesiones óseas traumáticas ni destructivas evidentes. Reservorio de quimioterapia en región pectoral derecha con extremo distal de catéter insinuado en aurícula derecha.
Impresión: Control Ca de vejiga, sin signos de diseminación torácica.